TC DE TÓRAX
HALLAZGOS: Vía aérea principal permeable. Engrosamiento de las paredes bronquiales bilateral. Opacidades parenquimatosas nodulares en vidrio esmerilado en la periferia del segmento posterior del lóbulo superior derecho, con pequeñas imágenes aéreas en su interior. Tenues densidades nodulares centrolobulillares en los lóbulos superiores, inespecíficos. No se observa derrame pleural ni neumotórax. Grandes vasos mediastínicos de calibre y trayecto conservado. Corazón de tamaño normal. Leve cantidad de líquido pericárdico. Adenopatías supraclaviculares, paratraqueales superiores e inferiores bilaterales, subcarinales, paraesofágicas y retrocrurales sin variaciones significativas de tamaño respecto a estudio del 16 de diciembre de 2013. Reservorio de quimioterapia en pared torácica anterior derecha con catéter con extremo en vena cava superior. Pequeñas fracturas de aspecto antiguo del 5to y 6to arco costal anterior izquierdo.
IMPRESIÓN DIAGNÓSTICA: Opacidades parenquimatosas en el lóbulo superior derecho, posiblemente de naturaleza inflamatoria- infecciosa. Considerar entre los diagnósticos diferenciales etiología fúngica. Adenopatías supraclaviculares y mediastínicas bilaterales sin cambios significativos.